TC de tórax
Hallazgos: Árbol traqueo-bronquial principal permeable. No se visualizan focos de condensación, derrame pleural ni nódulos pulmonares de aspecto sospechoso. Atelectasias subsegmentarias bibasales. Enfisema centroacinar y paraseptal moderado. Corazón de tamaño normal. No se visualiza derrame pericárdico. Mínima ateromatosis cálcica de troncos supraaórticos, aorta y arterias coronarias. Adenopatías mediastínicas de mayor tamaño en cadena paratraqueal derecha donde miden hasta 15 mm. Esqueleto torácico sin lesiones de aspecto infiltrativo. Hemangioma del cuerpo vertebral de T3 y nódulos de Schomrl en plataformas vertebrales de T6 y T7. Cambios degenerativos multisegmentarios.
Impresión: Moderado enfisema centroacinar y paraseptal. Mínima ateromatosis cálcica de troncos supraaórticos, aorta y arterias coronarias. Hemangioma del cuerpo vertebral de T3 y nódulos de Schomrl en plataformas vertebrales de T6 y T7. Adenopatías mediastínicas.